Tomografía computada de tórax
Hallazgos: Árbol traqueo-bronquial principal permeable. Cambios post quirúrgicos de lobectomía inferior izquierda. No se observa imágenes de condensación ni nódulos sospechosos. Mínimo engrosamiento pleural izquierdo liso, de aspecto residual. Pericardio sin alteraciones.Corazón de tamaño normal. Grandes vasos mediastínicos de trayecto y calibre normales. No se observan linfonodos mediastínicos aumentados de tamaño. Linfonodo axilar derecho Esqueleto torácico sin lesiones.
Impresión: Control de cáncer pulmonar operado, sin evidencias de recidiva local o diseminación intratorácica.